Descripción de hallazgos:
En el hemitórax derecho se observa leve a moderado derrame pleural. No se observan focos de condensación. En el hemitórax izquierdo se visualiza moderado derrame pleural, loculado, asociado a condensación atelectásica de gran parte del lóbulo inferior y de segmentos lingulares y subsegmento posterior del lóbulo superior. No se observa neumotórax. Leve a moderado derrame pericárdico. Linfonodos mediastínicos aumentados de tamaño, de hasta 11 mm de diámetro. Ateromatosis aórtica y de arterias coronarias. También se observan tres by pass coronarios. Leve a moderado derrame pericárdico.

Impresión diagnóstica:
Leve a moderado derrame pleural derecho. Moderado derrame pleural izquierdo loculado. Condensación atelectásica de gran parte del lóbulo inferior y el lóbulo superior izquierdo. Adenopatías mediastínicas. Corazón aumentado de tamaño. Leve a moderado derrame pericárdico.